TC de tórax
Hallazgos: Examen técnicamente adecuado, con buena opacificación de la arteria pulmonar y sus ramas. Trombo de aspecto agudo de la rama del segmento basal posterior del lóbulo inferior izquierdo. También se identifica otro pequeño defecto de llene central subsegmentario basal medial derecho. Tronco de la arteria pulmonar de 27 mm de diámetro. Cámaras cardiacas de tamaño conservado, con relación VD/VI < 1. Moderado derrame pericárdico de leve menor magnitud que en estudio previo, con densidad hemática. Se ha instalado un catéter pericárdico que ingresa por el tercer espacio intercostal paramediano izquierdo cuyo trayecto está inmediatamente adyacente a la arteria mamaria ipsilateral. El extremo inferior del catéter se encuentra proyectado haciael aspecto inferior. Tenue engrosamiento y aumento de la densidad de las partes blandas de la pared torácica anterior adyacentes al ingreso del catéter pericárdico, que puede corresponder un pequeño hematoma parietal. Árbol traqueobronquial principal permeable. Masa pulmonar en el lóbulo inferior derecho aspecto neoplásico, sin cambios. No se identifican focos de condensación. Atelectasias subsegmentarias bibasales. Leve a moderado derrame pleural bilateral, mayor a izquierda, de mayor magnitud en estudio previo. No se identifican adenopatías mediastínicas. Esqueleto torácico sin evidencia de lesiones traumáticas ni destructivas.
Impresión: Trombo embolismo pulmonar subsegmentario basal bilateral, de aspecto agudo, sin signos de sobrecarga ventricular. Moderado hemopericardio. Derrame pleural bilateral, mayor a izquierda, de mayor magnitud en estudio previo. Resto del estudio sin variaciones significativas.